Hallazgos: Árbol traqueo-bronquial principal permeable. Atelectasia subsegmentaria lingular inferior No se observa imágenes de condensación. Nódulo sólido en el segmento superior del lóbulo inferior derecho, mide 4 mm (imagen 156). No se observa derrame pleural. Superficie pleural lisa. Pericardio sin alteraciones. Corazón de tamaño normal. Grandes vasos mediastínicos de trayecto y calibre normales, ateromatosis aortica No se observa linfonodos mediastínicos aumentados de tamaño. Extenso compromiso esclerótico de todo el esqueleto torácico. No se observa fracturas. Reservorio derecho con catéter con extremo distal en aurícula derecha.
Impresión: Pequeño nódulo pulmonar derecho de naturaleza indeterminada. Compromiso esclerótico torácico difuso de aspecto secundario. Ateromatosis aórtica.